Informe de TC de tórax
Hallazgos: En el lóbulo inferior derecho se observa una masa central de 3,4 x 3,7 cm que se ubica en relación al bronquio del segmento superior, impresiona proyectarse hacia el lumen de este. Los contornos de la lesión son bien definidos, su estructura es heterogénea con calcificaciones gruesas y áreas de baja densidad. Distal a esta lesión se observa condensación de límites parcialmente definidos y broncograma mucoso. La lesión central parece ser accesible a la broncoscopia. Algunos nódulos centrolobulillares periféricos. Nódulo de 6 mm en el lóbulo superior derecho, ovalado de contornos bien delimitados (imagen 78). Nódulo de 5 mm el lóbulo inferior izquierdo (imagen 211) No se observa derrame pleural. Aorta torácica y arteria pulmonar de calibre conservado. Placas de ateroma en la pared aórtica. Corazón de tamaño normal. Ganglio subcarinal levemente aumentado de tamaño, mide 13 mm ganglio paratraqueal superior derecha de 9 mm. Estructura ósea sin lesiones destructivas o infiltrativas. Glándulas suprarrenales normales.
Impresión: Masa del lóbulo inferior derecho con componente endobronquial y condensación pulmonar periférica. Por sus características se puede un hamartoma en el diagnóstico diferencial. Se sugiere considerar evaluación histológica. Pequeños nódulos pulmonares inespecíficos.